Tomografía computada de tórax

Hallazgos:
Árbol traqueo-bronquial principal izquierdo permeable, con disminución de calibre de bronquios segmentarios para los lóbulos superior e inferior. A derecha existe obliteración del bronquio intermedio y severa disminución de ramas segmentarias del lóbulo superior, secundario a compresión extrínseca. Aumento de tamaño la gran masa cavitada derecha, mide 9,7 x 10 cm, presentan captación de contraste en sus paredes y una colección hidroaérea en su interior. Mayor componente de vidrio esmerilado y focos de condensación que rodean a la masa. Han aparecido imágenes de relleno alveolar y de vidrio esmerilado en el LSI. Aumento en tamaño y cantidad de los nódulos sólidos pulmonares bilaterales, el mayor de ellos de 17 mm en el lóbulo medio (imagen 213). Atelectasias subsegmentarias y engrosamiento del intersticio interlobulillar basal derecho. Leve enfisema paraseptal y centroacinar apical bilateral, sin cambios. Ha aparecido moderado derrame pleural derecho. Corazón de tamaño normal. Mínimo derrame pericárdico, sin cambios. Grandes vasos mediastínicos permeables, la vena yugular interna derecha y la AC común derecha presentan disminución de calibre secundaria a compresión extrínseca por adenopatías. Placas ateromatosas calcificadas aórticas. Se mantienen sin cambios significativos las adenopatías cervicales, mediastínicas e hiliares bilaterales, de mayor tamaño a derecha, formando conglomerados con centro hipodenso, de aspecto necrótico. La lesión lítica del cuerpo vertebral de T11 determina colapso y fractura del cuerpo vertebral, presenta mayor compromiso de elementos posteriores derechos y el componente con densidad de partes blandas se este extiende al canal raquídeo. Ha aparecido compromiso osteolítico del cuarto arco costal anterior derecho, sin fractura.

Impresión diagnóstica:
Aumento de tamaño de la masa pulmonar derecha abscedada, aparición de foco de relleno alveolar en lóbulo superior izquierdo, mayor extensión del compromiso secundario de los nódulos pulmonares bilaterales. Lesiones líticas en T11 con extenso componente de partes blandas intrarraquídeo y de cuarto arco costal derecho. Moderado derrame pleural derecho. Resto del estudio, sin cambios significativos.